TC de tórax

Descripción de hallazgos:
Árbol traqueobronquial principal permeable. Tubo de traqueostomía con el extremo distal a 41 mm de la carina. Indicativa menor extensión y densidad de la condensación basal derecha. Estabilidad de los cambios fibróticos bilaterales y del enfisema paraceptal conocidos. Ha aumentado el neumotórax bilateral, actualmente de leve moderada cuantía, mayor a izquierda. Adherencias pleuroparenquimatosas bilaterales que determinan la presencia de algunos lóculos aéreos de hasta 40 mm. Resolución completa del neumomediastino. No ha aparecido derrame pleural. Corazón de tamaño normal. No se observa derrame pericárdico. Grandes vasos mediastínicos de calibre y trayecto normales. Ateromatosis cálcica aortocoronaria y supraórtico. Persiste adenopatía paratraqueal derecha de 12 mm. Catéter venoso epicutáneo izquierdo con el extremo distal en la vena innominada, sin cambio de posición. Sonda enteral con el extremo distal en situación infradiafragmática.

Impresión:
Leve-moderado neumotórax bilateral parcialmente loculado, de mayor cuantía a izquierda. Resolución casi completa de la condensación basal derecha. Resolución total del neumomediastino. Resto del examen sin cambios significativos.